Tomografía computada de tórax

Descripción de hallazgos:
Árbol tráqueo-bronquial principal permeable. Grandes vasos mediastínicos de trayecto y calibre normal, con calcificaciones parietales aórticas. Bandas atelectásicas bilaterales en relación a focos cicatriciales con dilatación bronquial. Pequeños focos de condensación bilaterales periféricos y algunos con distribución peribronquial, sin cambios respecto a examen previo. Se han agregado dos pequeños focos periféricos en el segmento posterior del lóbulo superior derecho y en el segmento anterior del lóbulo superior izquierdo. No se observan linfonodos mediastínicos aumentados de tamaño. No se observa derrame pleural ni neumotórax. Corazón de tamaño normal. Calcificaciones de las válvulas aórtica y mitral.

Impresión:
Bandas cicatriciales bilaterales. Focos de condensación periféricos. Puede estar en el contexto de una neumonía organizada.